Tomografía computada de tórax
Descripción de hallazgos: Árbol traqueo-bronquial principal permeable. No se observa imágenes de condensación ni nódulos pulmonares mayores de 5 mm. Superficie pleural y pericardio sin alteraciones. Grandes vasos mediastínicos de calibre y trayecto normales. Corazón de tamaño normal. No se identifica linfonodos mediastínicos ni axilares aumentados de tamaño. Persiste la pequeña imagen esclerótica de aspecto no agresivo en el quinto arco costal derecho, sin cambios. No se observa lesiones óseas traumáticas ni infiltrativas.
Impresión diagnóstica: Estudio sin evidencias de diseminación intratorácica.